Informe de TC de tórax
Hallazgos: Árbol traqueo-bronquial principal permeable. Aumento de grosor de las paredes bronquiales, algunas bronquiectasias cilíndricas aisladas y numerosos tapones mucosos. No se observan imágenes de condensación. No se observa derrame pleural. Se observan numerosos linfonodos aumentados de tamaño en mediastino medio, de hasta 13 mm de diámetro en el eje menor. Adenopatías hiliares bilaterales, con calcificaciones en hilio izquierdo. Corazón de tamaño normal.
Impresión: Patología de la vía aérea caracterizada por bronquiectasias cilíndricas, aumento de grosor de las paredes y tapones mucosos. En el contexto de paciente asmático, se sugiere considerar la posibilidad de Aspergillosis broncopulmonar alérgica.